TC de tórax
Descripción de hallazgos: Árbol traqueo-bronquial principal permeable. Se observa engrosamiento de las paredes bronquiales, especialmente en el lóbulo inferior izquierdo. Nódulos descritos previamente sin cambios significativos, el mayor a izquierda en el segmento apicoposterior de 5mm, y el mayor a derecha de 7 mm en el segmento basal lateral del lóbulo inferior. No han aparecido nuevos nódulos. En el segmento basal posterior del LII se observa opacidad en vidrio esmerilado y pequeñas áreas de relleno alveolar, no presente en estudio previo. Superficies pleurales y pericardio sin alteraciones. Corazón de tamaño normal. Grandes vasos mediastínicos de calibre y trayecto normales. No se observa linfonodos mediastínicos mayores de 10mm. Algunos focos escleróticos en arcos costales y pequeñas imágenes radiolúcidas en cuerpos vertebrales y externa, inespecíficos.
Impresión: Control de nódulos pulmonares, sin cambios en relación a estudio previo. Opacidad en vidrio esmerilado y de relleno alveolar en el lóbulo inferior izquierdo, sugerente de proceso inflamatorio - infeccioso. Resto sin cambios significativos.